Informe de TC de tórax

Hallazgos:
Árbol traqueo-bronquial principal permeable. Leve dilatación bronquiolar en lóbulos inferiores, sin cambios. Resolución casi completa del neumonediastino, persistiendo compromiso leve a nivel del mediastino anterior. Los focos pulmonares han experimentado retracción, con aumento de su densidad y disminución de volumen de los lobulos comprometidos, apreciándose además mayor reticulación y dilatación bronquiolar, como signos de organización. . Nuevos focos de vidrio esmerilado periférico en língula. Corazón de tamaño normal. No se observa derrame pericárdico. Grandes vasos mediastínicos sin alteraciones. Superficies pleurales sin alteraciones. No se observan linfonodos mediastínicos aumentados de tamaño. Esqueleto torácico sin lesiones de aspecto agresivo.

Impresión:
Resolución casi completa del neumomediastino, persistiendo compromiso a nivel del mediastino anterior. Signos de organización en los focos pulmonares, y aparición de foco en vidrio esmerilado lingular.